Informe de TC de tórax
Descripción de hallazgos: Árbol traqueo-bronquial principal permeable. Derrame pleural severo a derecha, tabicado, con zonas de engrosamiento irregular pleural hacia posterior y basal. Atelectasia completa de LID, de lóbulo medio y parcial del lóbulo superior derecho. Leve derrame pleural izquierdo. Opacidades en vidrio esmerilado en el lóbulo superior izquierdo. Nódulo de límites mal definidos en la língula, de 19 mm, heterogéneo con el uso de contraste, asociado a aumento del tejido adiposo extrapleural. Grandes vasos mediastínicos de trayecto y calibre normales. Ateromatosis aórtica y de arterias coronarias. Corazón de tamaño normal. Pericardio sin alteraciones. Conglomerado de adenopatías hiliares izquierdas de 40 x 24 mm. Lesión de partes blandas de aspecto infiltrativo y de límites imprecisos en la región axilar derecha, de 61 x 41 mm que envuelve los vasos a ese nivel. Lesiones escleróticas en cuerpos vertebrales T4, T7, T8 y T10. En cortes de abdomen superior se observa dilatación de la vía biliar. Mastectomía derecha.
Impresión: Severo derrame pleural derecho, con engrosamiento irregular de la pleura sospechoso de un compromiso neoplásico. Atelectasia pulmonar derecha asociada al derrame. Leve derrame izquierdo. Nódulo pulmonar izquierdo y adenopatías hiliares ipsilaterales de aspecto neoplásico. Lesiones escleróticas óseas, con mayor probabilidad secundarias. Masa axilar derecha de aspecto neoplásico.